INFORME DE TC DE TÓRAX
DESCRIPCIÓN DE HALLAZGOS: Examen técnicamente adecuado, con buena opacificación de la arteria pulmonar y sus ramas. No se observan defectos de llene en el árbol arterial pulmonar compatibles con trombos. Tronco de la arteria pulmonar de 25 mm de diámetro. Cámaras cardiacas de tamaño conservado, con relación VD/VI < 1. Aorta de calibre normal, con placas de ateroma parietales. No se observan linfonodos mediastínicos aumentados de tamaño. Linfonodos paraesofágicos de hasta 7 mm. Corazón de tamaño normal. Pericardio sin alteraciones. Calcificaciones coronarias. Árbol traqueo-bronquial principal permeable. No se observa imágenes de condensación ni derrame pleural. En el segmento anterior del lóbulo superior derecho se identifica un nódulo de 3 mm. Atelectasias subsegmentarias bibasales. Leve engrosamiento del intersticio axial y septal bilateral, asociado a tenues opacidades en vidrio esmerilado y algunas densidades centrolobulillares bilaterales, también en vidrio esmerilado. Esqueleto torácico sin lesiones. Aumento difuso de tamaño de la glándula tiroides.
IMPRESIÓN DIAGNÓSTICA: Examen sin evidencias de tromboembolismo pulmonar. Signos de edema intersticial pulmonar bilateral. Ateromatosis aortocoronaria.